Tomografía computada de tórax

Hallazgos:
Árbol traqueo bronquial principal permeable. Opacidades lineales y leve ocupación del espacio aéreo apical izquierdo de aspecto post actínico. No se identifican focos de condensación. Persiste el pequeño nódulo en el segmento apicoposterior de lóbulo superior izquierdo (imagen 106) de menor tamaño del estudio anterior, mide 2 mm (previamente 4 mm) Nódulo pericisurales, de morfología triangular, menores de 5 mm, sin cambios. No se identifica derrame pleural ni pericárdico. Estenosis de la vena yugular interna izquierda. Los restantes grandes vasos mediastínicos y porciones visibles de los vasos cervicales impresionan de calibre y trayecto conservado. Corazón de tamaño normal. No se identifica derrame pericárdico. No hay evidencia de adenopatías hiliares, mediastínicas ni axilares. Persiste la hernia diafragmática posteromedial izquierda, con anillo herniario de 10 x 10 mm y saco de aproximadamente 27 x 46 x 93 mm con contenido adiposo. Esqueleto torácico visible sin alteraciones.

Impresión diagnóstica:
Nódulo sólido del lóbulo superior izquierdo, de menor tamaño. Hernia diafragmática posteromedial izquierda, sin signos de complicación aguda actual. Estenosis de vena yugular interna izquierda.